Tomografía computada de tórax

Hallazgos:
Vía aérea principal permeable. No se observa focos de condensación ni nódulos sospechosos. Nódulo sólido con calcificación central de 4 mm en el segmento apical del LSD (imagen 73), de aspecto benigno. Nódulo intracisural derecho de 2 mm (imagen 117), compatible con linfonodo. Bandas atelectásicas bilaterales, de predominio basal. Placas pleurales parcialmente calcificadas bilaterales compromiso en la pleura diafragmática y costal y, en menor medida, mediastínica, sin afectar los ápices ni los recesos costofrénicos. No se identifica derrame pleural. Corazón de tamaño normal. Calcificación de vasos coronarios. No se aprecia derrame pericárdico. Engrosamiento parietal circunferencial de hasta 9 mm de aorta ascendente y proximal del arco aórtico que capta medio de contraste. Grandes vasos mediastínicos permeables, de calibre normal. Ateromatosis aórtica y de vasos supraaórticos. No se observa linfonodos mediastínicos mayores de 10 mm. Esqueleto torácico sin lesiones traumáticas ni destructivas. Esófago dilatado, con contenido hidroaéreo. Hernia hiatal, con ascenso de la unión esofagogástrica y parte del fondo gástrico.

Impresión:
Engrosamiento parietal de aorta ascendente y proximal del arco aórtico compatible con aortitis. Placas pleurales calcificadas bilaterales, según lo descrito, compatibles con enfermedad pleural asociada a asbesto. Ateromatosis aortocoronaria y de vasos supraaórticos. Dilatación esofágica. Hernia hiatal.